Tomografía computada de tórax
Hallazgos: Tubo traqueal insinuado en bronquio fuente derecho. Defecto de la pared posterior del tercio inferior de la tráquea de menor tamaño que en examen previo. Algunas secreciones traqueobronquiales con un tapón mucoso en el bronquio del segmento superior y de los segmentos basales del lóbulo inferior derecho. Disminución de las opacidades pulmonares alveolares bilaterales, con resolución parcial del foco de condensación de la língula y del lóbulo inferior izquierdo, predominando el componente atelectásico actualmente. Lesión nodular lingular de 12 mm presente en el estudio previo, con aparición de una pequeña porción central hipodensa sugerente de cavitación. Ha aparecido una condensación y atelectasia segmentaria lateral del lóbulo medio. Derrame pleural bilateral leve mayor a derecha, de menor cuantía que en examen previo. Atelectasia pasiva adyacente al derrame. Grandes vasos mediastínicos y corazón sin cambios. Vía venosa yugular derecha con extremo distal en aurícula derecha. Vía venosa yugular izquierda con extremo distal en tronco venoso braquicefálico derecho. Sonda enteral con extremo distal infradiafragmático.
Impresión: Disminución del compromiso pulmonar al comparar con estudio anterior. Atelectasia y condensación segmentaria lateral del lóbulo medio y atelectasias pasivas parciales de ambos lóbulos inferiores. Derrame pleural bilateral leve de menor cuantía que en examen previo. Defecto en la pared posterior de la región inferior de la traquea de menor tamaño que en examen previo.